TC DE TÓRAX
HALLAZGOS: Vía aérea principal permeable. No se observa focos de condensación. Algunas densidades nodulares periféricas en los lóbulos superiores de hasta 4 mm, que pudieran estar en relación hábito tabáquico. No se observa derrame pleural. Grandes vasos mediastínicos de calibre conservado, con algunas placas de ateromas parcialmente calcificadas aórticas. Corazón de tamaño normal. Linfonodos mediastínicos de tamaño normal. Imagen con densidad de tejido adiposo que compromete la región apical del hemitórax y el mediastino superior a derecha, improntando la superficie pleural, de contornos bien definidos y con finas imágenes lineales densas que pudieran corresponder a tabiques, que mide aproximadamente 74 x 83 mm en sus mayores dimensiones en el plano axial. Imágenes quísticas corticales renales bilaterales.
IMPRESIÓN: Lesión de estirpe lipomatosa pleuromediastínica derecha. Ateromatosis cálcica aórtica. Quistes renales bilaterales.